Tomografía computada de tórax

Descripción de hallazgos:
En el segmento ápico-posterior del lóbulo superior izquierdo se observa un nódulo de 15 mm de diámetro de contorno irregular, con un tracto lineal hacia la superficie pleural. En el segmento apical del lóbulo superior derecho se identifica un nódulo con atenuación en vidrio esmerilado de 6 mm de diámetro. En el segmento superior del lobulo inferior derecho se identifica 2 nódulos con atenuación en vidrio esmerilado, de 5 mm de diámetro. En el segmento basal anterior del lóbulo inferior derecho se identifica un nódulo periférico adyacente a la cisura, de aproximadamente 3,7 mm de diámetro con atenuación en vidrio esmerilado. En el segmento basal posterior del lóbulo inferior izquierdo se identifica un nódulo de 4 mm de diámetro. En el lóbulo medio se identifica un nódulo adosado a la superficie pleural de 3,6 mm de diámetro. En el segmento basal posterior del lóbulo inferior derecho se identifica un nódulo adosado a la superficie pleural de 6 mm de diámetro. Las estructuras vasculares mediastínicas no presentan alteraciones. No se observan linfonodos mediastínicos aumentados de tamaño. Cámara cardiaca de tamaño normal. No se observa derrame pleural. El árbol bronquial se observa permeable.

Impresión:
Nódulo del segmento ápico-posterior del lóbulo superior izquierdo con características sugerentes de malignidad. Nódulos pulmonares de naturaleza indeterminada.Los nódulos adosados a la superficie pleural posiblemente corresponden a linfonodos intrapulmonares.